Descripción de hallazgos: Árbol traqueo-bronquial principal permeable. Pulmones adecuadamente insuflados, sin imágenes de condensación. No se observan nódulos pulmonares mayores de 3 mm. No se observa derrame pleural. Corazón de tamaño normal. Grandes vasos mediastínicos sin alteraciones. Placas de calcio en la pared aórtica. No se observan linfonodos mediastínicos aumentados de tamaño. Hernia hiatal por deslizamiento. Esqueleto torácico sin alteraciones significativas.
Impresión: Hernia hiatal por deslizamiento. Aterosclerosis aórtica.